Hallazgos: Masa pulmonar de 3.2 cm en segmento apical del lóbulo superior derecho de forma irregular. No observo otras masas ni nódulos pulmonares. No observo signos de linfangitis carcinomatosa. No hay evidente derrame pleural. La aorta y la arteria pulmonar son de calibre normal. Hay numerosos linfonodos en la ventana aorto pulmonar y patraqueales, alcanza hasta 10 mm de diámetro menor en ubicación paratraqueal inferior derecha y hasta 8 mm en ubicación paratraqueal alta a derecha. Corazón de tamaño normal. Extensas calcificaciones de las arterias coronarias. No observo derrame pericárdico. Esófago torácico de características normales. En los cortes que incluyen la región cervical llama la atención una extensa lesión hipodensa que reemplaza al lóbulo tiroideo derecho.
Impresión: Lesión de aspecto neoplásico del lóbulo superior derecho que debe corresponder a la lesión primaria, broncogénica, Adenopatías múltiples en ventana aorto pulmonar y paratraqueales, voluminosa lesión hipodensa en lóbulo tiroideo dereho, se sugiere su evaluación complementaria con ultrasonido. Adenopatías en ventana aorto pulmonar y paratraqueales.